HALLAZGOS:
Vía aérea principal permeable. Leve ascenso del hemidiafragma izquierdo. No se observa imágenes de condensación. Los nódulos pulmonares derechos previamente descritos no muestran variaciones. Persiste opacidad pulmonar focal de aproximadamente 15 mm en el segmento posterior del lóbulo superior derecho sin variaciones. Atelectasia redonda en el segmento lingular inferior sin cambios. No se observa derrame pleural. Grandes vasos mediastínicos de trayecto y calibre normales. Corazón de tamaño normal. Calcificaciones en arterias coronarias. No se observa linfonodos mediastínicos aumentados de tamaño. Linfonodo paracardiaco derecho de 4 mm, sin cambios. Catéter venoso central derecho con extremo en aurícula derecha. Calcificaciones periarticulares en hombro derecho. Fracturas costales de 6to y 7mo arco costales izquierdos de aspecto antiguo. Pequeñas hernias diafragmáticas posteriores con contenido adiposo.

IMPRESIÓN DIAGNÓSTICA:
Opacidad focal pulmonar derecha estable en tamaño. Pequeña atelectasia redonda lingular sin cambios. Pequeños nódulos pulmonares derechos sin variaciones. Ateromatosis de arterias coronarias.